Hallazgos: Tráquea y bronquios principales permeables. Pulmones adecuadamente insuflados, sin focos de condensación. No se identifican nódulos mayores a 4 mm. Pleura y pericardio sin alteraciones. Corazón de tamaño normal. Grandes vasos mediastínicos de calibre y trayecto normales. No se observan linfonodos mediastínicos ni hiliares mayores a 10 mm. No se identifican lesiones óseas traumáticas ni destructivas. Pseudoarticulación entre la sexta y séptima costillas izquierdas, a nivel de su arco posterior.
Impresión: Tomografía computada de tórax sin hallazgos patológicos.